TC de tórax
Hallazgos: Tráquea y bronquios permeables. No se observan focos de condensación. Persiste un nódulo en vidrio esmerilado de 11 mm en el segmento basal posterior del lóbulo inferior derecho con pequeño componente quístico con contenido aéreo en su interior. No se identifican otras lesiones nodulares sospechosos. Estructuras vasculares mediastínicas de trayecto y calibre normales. No se observa linfonodos mediastínicos aumentados de tamaño. Corazón de tamaño normal. Pericardio fino. Estructura ósea sin lesiones.
Impresión: Nódulo subsólido persistente con componente quístico, sospechoso de una lesión neoplásica.